DESCRIPCIÓN DE HALLAZGOS:
Artefacto de movimiento respiratorio. Vía aérea principal permeable. Leve engrosamiento parietal bronquial. Trazas de enfisema pulmonar centroacinar. Leve engrosamiento septal apical bilateral, inespecífico. Opacidades nodulares centrolobulillares mal definidas en todos los lóbulos pulmonares, centrales, asociadas a focos de vidrio esmerilado y a un foco de condensación basal lateral en el lóbulo inferior izquierdo. Atelectasias subsegmentarias bibasales. No se observa derrame pleural ni pericárdico. Corazón de tamaño normal. Ateromatosis coronaria. Grandes vasos mediastínicos de calibre normal. Ateromatosis aórtica y de vasos supraaórticos. Adenopatía paratraqueal inferior derecha de 11 mm. Linfonodo subcarinal calcificado. No se observan lesiones óseas de aspecto agresivo. Fractura con esclerosis y colapso de los cuerpos vertebrales T8 y T11, con leve pérdida del alineamiento del muro posterior vertebral. Hernia hiatal por deslizamiento. Pequeño nódulo hipodenso exofítico renal izquierdo, posiblemente quiste.

IMPRESIÓN DIAGNÓSTICA:
Hallazgos compatibles con neumonía multifocal. Adenopatía mediastínica derecha. Fractura de los cuerpos vertabrales T8 y T11. Ateromatosis aortocoronaria y de vasos supraaórticos. Hernia hiatal.